Hallazgos:
Se obtiene contraste adecuado de la arteria pulmonar y sus ramas. El tronco de la arteria pulmonar mide 2.5 cm. Se identifican defectos de llene a nivel de las ramas interlobares de ambos pulmones, con extensión hacia segmentos basales de los lóbulos inferiores, segmento lingular y lobulo medio. Relación VD-VI menor a 1. Vasos supraaórticos de origen normal. Aorta ascendente y descendente permeables, de calibre normal. No se observan adenopatías mediastínicas. Silueta cardíaca de tamaño normal. Pulmones bien insuflados. A nivel basal posterior del lóbulo inferior derecho se observan algunas bandas atelectasicas y pequeñas opacidades en vidrio esmerilado que podrían corresponder a pequeñas áreas de hemorragia. Árbol traqueo bronquial permeable.

Impresión:
Tromboembolismo pulmonar bilateral, según lo descrito, sin signos de sobrecarga ventricular derecha.